TC de tórax
Hallazgos: Árbol tráqueo-bronquial principal permeable. Leve neumotórax izquierdo. Tubo pleural con extremo en la región apicoposterior del hemitórax ipsilateral. No se observa focos de condensación, bulas ni quistes pulmonares. Atelectasias subsegmentarias en lóbulos superiores e inferiores. Nódulo sólido de 6 mm en la língula. No se observa derrame pleural. Discreto engrosamiento pleural apical medial izquierdo. Grandes vasos mediastínicos de trayecto y calibre normales. Corazón de tamaño normal. No se observa linfonodos mediastínicos aumentados de tamaño. Mínimo enfisema de las partes blandas de la pared torácica izquierda. Pequeña hernia hiatal por deslizamiento.
Impresión diagnóstica: Leve neumotórax izquierdo. Nódulo pulmonar lingular de naturaleza indeterminada,